TC de tórax
Hallazgos: Vía aérea principal permeable. Tubo traqueal con extremo distal insinuado en el bronquio fuente derecho. Atelectasia completa del lóbulo inferior derecho y casi completa del lóbulo inferior izquierdo. Persiste similar extensión del compromiso con relleno alveolar y vidrio esmerilado peribroncovascular en los lóbulos superiores, mayor a derecha, pero los focos de condensación han disminuido levemente de densidad. Ha aumentado el derrame pleural bilateral, actualmente moderado a derecha y leve a izquierda, sin signos de loculación. Corazón y vasos del mediastino sin cambios, no se observa derrame pericárdico. Dos catéteres yugulares derechos con extremos insinuados en aurícula derecha y catéter central de inserción periférica izquierdo con extremo distal en vena cava superior. Sonda enteral avanzada a abdomen. Fracturas de arcos costales anteriores derechos con signos de consolidación en evolución y secuelas de fracturas costales anteriores izquierdas.
Impresión diagnóstica: Intubación monobronquial derecha. Aumento del derrame pleural bilateral. Leve disminución de densidad de los focos de relleno alveolar de los lóbulos superiores. Resto sin cambios.